TC de tórax

Hallazgos:
Vía aérea principal permeable. No se observa focos de condensación ni nódulos pulmonares sospechosos. No se identifica derrame pleural. Grandes vasos mediastínicos de calibre conservado. Calcificaciones parietales aórticas, sin compromiso de su porción ascendente; se observa algunas placas en la región sinusal, en el arco y la aorta descendente. Corazón de tamaño normal. Calcificaciones coronarias. No se observa derrame pericárdico. Linfonodos mediastínicos de tamaño normal. Esqueleto torácico sin lesiones destructivas. Calcificaciones puntiformes en ambos senos renales.

Impresión:
Ateromatosis aortocoronaria.